INFORME DE TC DE TÓRAX

HALLAZGOS:
Árbol traqueo-bronquial principal permeable. Opacidades pulmonares lineales asociadas a bronquiolectasias por tracción y retracción pleural, con tenues opacidades en vidrio esmerilado, a nivel del lóbulo superior e inferior izquierdos, no visualizados en examen previo, que son compatibles con secuelas actínicas. No se observan nódulos pulmonares. No se observa derrame pleural. Corazón de tamaño normal. Grandes vasos mediastínicos de trayecto y calibre normales. No se observan linfonodos mediastínicos aumentados de tamaño. Esqueleto torácico sin lesiones. Cambios postquirúrgicos en la región axilar izquierda asociado a un nódulo de 4 mm que presenta realce.

IMPRESIÓN:
Los hallazgos descritos en el parénquima pulmonar izquierdo son compatibles con secuelas actínicas. Pequeño nódulo cutáneo axilar izquierdo que puede corresponder a una recidiva tumoral o cambios post-quirúrgicos.